Antecedentes clínicos: Infarto al miocardio. Disección coronaria. Obs enfermedad del tejido conectivo.
Hallazgos: En el territorio vascular pulmonar no se observan defectos de llene que sugieran trombos. El tronco de la arteria pulmonar es de calibre normal. Aorta torácica de trayecto y calibre conservado. Corazón con leve dilatación del VI. Tráquea y bronquios permeables, de calibre conservado. Leve engrosamiento bronquial bilateral. No se observan focos de condensación ni nódulos sospechosos. Opacidades hipoventilatorias posteriores bilaterales. Escasas imágenes de enfisema en el lóbulo superior derecho. No se observa derrame pleural.
Impresión: Leve enfisema pulmonar.